TOMOGRAFÍA COMPUTADA DE TÓRAX
HALLAZGOS: Árbol traqueo-bronquial principal permeable. Focos de condensación parcheados bilaterales, de predominio peribroncovascular y basal, que en los lóbulos superiores se acompañan de algunas áreas de vidrio esmerilado. No se observa derrame pleural. Pericardio sin alteraciones. Corazón de tamaño normal. Grandes vasos mediastínicos de trayecto y calibre normales. Adenopatías paratraqueales anteriores y subcarinales. No se observan lesiones de destructivas en el esqueleto torácico.
IMPRESIÓN: Neumonía multifocal bilateral. Patron sugerente COVID.